Descripción de hallazgos: Arbol traqueo-bronquial principal permeable. Condensaciones pulmonares en ambas bases de aspecto atelectásico. Bronquiectasias y bandas atelectásicas en lóbulo medio. Leve derrame pleural izquierdo. No se observan nódulos pulmonares mayores a 4 mm. Corazón de tamaño aumentado. Grandes vasos mediastínicos de trayecto y calibre habituales. El tronco de la arteria pulmonar mide 26 mm, la aorta ascendente 32 mm y la aorta descendente 26 mm. Ateromatosis calcificada aórtica y en ramas supraaórticas. Calcificaciones de arterias coronarias. Calcificaciones en válvula aórtica y mitral. No se observa derrame pericárdico. Se observan linfonodos mediastínicos menores a 10 mm. En el esqueleto torácico no se observan lesiones óseas destructivas.
Impresión diagnóstica: Condensaciones bibasales de aspecto atelectásico. Bronquiectasias y bandas atelectásicas en lóbulo medio. Leve derrame pleural izquierdo. Corazón de tamaño aumentado. Ateromatosis calcificada aórtica, supraaórtica y coronaria. Calcificaciones valvulares aórtica y mitral.